Hallazgos: Árbol traqueo-bronquial principal permeable. Pulmones adecuadamente insuflados, sin imágenes de condensación. Nódulos el segmento anterior (imagen 121) del lóbulo superior izquierdo, que mide 4 mm, sin cambios respecto a estudio previo. No han aparecido otros nódulos. Pequeños nódulos paracisurales en pulmón izquierdo, con características de linfonodos intrapulmonares. Superficies pleurales y pericardio sin alteraciones. Corazón de tamaño normal. Grandes vasos mediastínicos de trayecto y calibre normales. Leve dilatación de una arteria bronquial desde la aorta descendente proximal hacia el hilio derecho, mide 4 mm. No se observa linfonodos mediastínicos aumentados de tamaño. Esqueleto torácico sin lesiones. Cambios degenerativos de columna vertebral.
Impresión: Pequeño nódulo en lóbulo superior izquierdo, sin cambios.